Tomografía computada de tórax
Hallazgos: Arbol tráqueo-bronquial permeable. Vasos mediastínicos sin alteraciones. No observo linfonodos mediastínicos aumentados de tamaño. Pulmones bien insuflados. En el pulmón izquierdo en los segmentos apicoposterior del lóbulo superior y basal antero-medial del lóbulo inferior, se observan dos nódulos de 8,8 mm y 7 mm de diámetro, respectivamente, de densidad homogénea, que no presentan calcificaciones. En el pulmón derecho, en el lóbulo superior y medio, se observan dos nódulos calcificados de aspecto benigno. Corazón de tamaño normal. No observo derrame pleural.
Impresión: Nódulos sólidos izquierdos, en los segmentos ya descritos, que por el antecedente clínico, posiblemente correspondan a implantes secundarios.